Tomografía computada de tórax

Hallazgos:
Examen técnicamente adecuado, con buena opacificación de la arteria pulmonar y sus ramas. Defectos de llene compatibles con trombos, que comprometen ramas segmentarias para los lóbulos superior e inferior en forma bilateral. Tronco de la arteria pulmonar de 26 mm de diámetro. Cámaras cardiacas de tamaño conservado, con relación VD/VI < 1. Grandes vasos mediastínicos de trayecto y calibre normales. No se observan linfonodos mediastínicos aumentados de tamaño. Superficies pleurales y pericardio sin alteraciones. Árbol traqueo-bronquial principal permeable. Pulmones sin imágenes de condensación ni nódulos de aspecto sospechoso. Bandas atelectásicas bibasales. Esqueleto torácico sin lesiones.

Impresión:
Signos de tromboembolismo pulmonar para ramas segmentarias en forma bilateral, sin signos de sobrecarga ventricular derecha.